INFORME DE TC DE TÓRAX
HALLAZGOS: Traquea y bronquios principales permeables. Atelectasia cicatricial del segmento apical y posterior del lóbulo superior derecho, con agrupamiento y dilatación de estructuras bronquiales. Enfisema paraseptal. En la base posterior derecha se observa formaciones quisticas periféricas de pared engrosada y con contenido hipodenso en su espesor sugerentes de bulas sobreinfectadas. En ambos lobulos inferiores se observa además formaciones quisticas alargadas, de paredes gruesas y parcialmente ocupadas por contenido hipondenso, que
IMPRESIÓN: Aorta y arteria pulmonar de calibre normal. Se observa una arteria bronquial levemente dilatada que se origina en la cara anterior de la aorta descendente bajo el nivel de la carina (7° vertebra dorsal) y otra de mayor calibre desde la cara inferomedial a la altura de la 6° vertebra dorsal. La primera da ramas para ambos hilios, la segunda da ramas para el hilio derecho y una rama intercostal que da origen a vasos transpleurales en el segmento superior del lobulo superior derecho. Placas calcificadas en las paredes aorticas. Minimo derrame pleural derecho.